Informe de TC de tórax

Hallazgos:
Artefacto por movimiento respiratorio en las bases pulmonares, que degrada la calidad del estudio. Buena opacificación de la arteria pulmonar y sus ramas. No se observa defecto de llene en el árbol arterial pulmonar principal, compatible con trombos. El tronco de la arteria pulmonar de calibre normal, mide 25 mm de diámetro. Cámaras cardiacas de tamaño conservado, con relación VD/VI menor a 1. Ateromatosis de arterias coronarias. Aorta torácica permeable y de calibre conservado, sin hematomas parietales ni flap de disección. Presenta placas de ateroma calcificadas parietales. No se observa dilatación de arterias bronquiales ni evidencia de sangrado activo. Árbol traqueo bronquial principal permeable. Extensa opacidad en vidrio esmerilado que compromete la totalidad del lóbulo inferior izquierdo y otros pequeños focos en la periferia del lóbulo superior ipsilateral. Vidrio esmerilado y fino retículo subpleural en el pulmón derecho, mayor en el lóbulo inferior. Se identifican dos pequeños nódulos pulmonares calcificados derechos, de 3 mm en el lóbulo medio (imagen 160) y otro de 4 mm en el segmento posterior del lóbulo superior (imagen 151), benignos. No se observa nódulos sospechosos. No se observa derrame pleural. No se observa linfonodos mediastínicos aumentados de tamaño. Esqueleto torácico sin lesiones traumáticas evidentes. Prominente osteofitos en la columna dorsal. Tenue alteración de la densidad del esqueleto torácico, que puede estar en contexto de enfermedad de base. Sonda enteral con extremo distal en cámara gástrica.

Impresión:
Examen sin evidencias de tromboembolismo pulmonar ni sangrado activo. Los hallazgos descritos en el parénquima pulmonar izquierdo son sugerentes de hemorragia alveolar. El compromiso pulmonar derecho puede estar dado por hemorragia alveolar o por enfermedad intersticial difusa de base. Ateromatosis aortocoronaria.